Informe de TC de tórax

Descripción de hallazgos:
Tubo endotraqueal a 7 cm de la carina. Sonda de alimentación con extremo distal hacia el estomago. Vía venosa central ingresando por vena subclavia derecha con extremo distal en vena cava superior. Árbol tráqueo-bronquial principal permeable, escasa cantidad de secreción en la carina. Grandes vasos mediastínicos de trayecto y calibre normal. Calcificación del ligamento arteriovenoso, adyacente al cual se observa pequeño defecto de llene a nivel del istmo aortico. No se observa hematoma periaortico. Corazón de tamaño normal, no se observa derrame pericardico. No se observa linfonodos mediastínicos aumentados de tamaño Áreas parcheadas de aumento de la atenuación en vidrio esmerilado de predominio central en forma bilateral. En el campo pulmonar izquierdo se observa múltiples formaciones nodulares de hasta 16 mm de diámetro mayor, que podrían corresponder a áreas de contusión pulmonar. Leve neumotórax bilateral. Existe un tubo de drenaje con extremo distal ubicado anterior al lóbulo superior derecho. Moderado derrame pleural bilateral con pequeñas atelectasias pasivas de ambos lóbulos inferiores. Múltiples fracturas costales asociado a enfisema de las partes blandas de la pared torácica.

Impresión:
Pequeño defecto de llene a nivel del istmo aórtico que podría reflejar un trauma aortico contuso. Se sugiere controlar con angioTC de aorta. Múltiples imágenes nodulares en el pulmón izquierdo que podrían corresponder a áreas de contusión o hematomas. Neumotorax laminar bilateral. Áreas parcheadas de aumento de la atenuación en vidrio esmerilado sugerentes de edema intersticial. Moderado derrame pleural bilateral con pequeñas atelectasias pasivas de ambos lóbulos inferiores. Múltiples fracturas costales asociado a enfisema de las partes blandas.